Tomografía computada de tórax
Descripción de hallazgos: Vía aérea principal permeable. Opacidades en vidrio esmerilado y focos de relleno alveolar bilaterales, de predominio peribroncovascular, parcheados, mayor hacia los lóbulos superiores y tercio medio. No se aprecia engrosamiento de los septos interlobulillares. Derrame pleural bilateral, no presente en examen anterior. En este estudio no se logran caracterizar los elementos de fibrosis. Quiste pulmonar en el lóbulo inferior derecho, sin cambios. Tronco arteria pulmonar de calibre conservado. La aorta ascendente mide hasta 40 mm. Corazón de tamaño normal. Linfonodos mediastínicos menores de 10 mm. Esqueleto sin lesiones destructivas. Se ha instalado un catéter venoso central derecho con extremo distal en la aurícula derecha. Aneurisma calcificado de la arteria esplénica.
Impresión: Opacidades en empedrado loco(crazy paving),, considerar una hemorragia alveolar como primera posibilidad dado el contexto clínico. Derrame pleural bilateral de mayor cuantía respecto a examen anterior.